Tomografía computada de tórax
Descripción de hallazgos: Árbol traqueo-bronquial principal permeable. Pulmones adecuadamente insuflados. Se observan pequeñas opacidades lineales menores de 4 mm sin variaciones. En la actualidad no se observa el nódulo subsolido de segmento superior de del lóbulo inferior izquierdo. Pequeñas bulas apicales sin variaciones. No se observan focos de condensación. Superficies pleurales y pericardio sin alteraciones. Corazón de tamaño normal. Grandes vasos mediastínicos de trayecto y calibre normales. No se observan linfonodos mediastínicos aumentados de tamaño.
Impresión diagnóstica: Resolución de nódulo en vidrio esmerilado del LII, lo que sugiere que correspondía a lesión inflamatoria. Pequeñas opacidades pulmonares de aspecto benigno, estables.